Hallazgos:
Tráquea y bronquios principales permeables. Múltiples focos de condensación y vidrio esmerilado bilaterales, de distribución peribroncovascular y predominio apical. No se identifican nódulos pulmonares. Leve engrosamiento septal liso pulmonar bilateral. Derrame pleural bilateral de moderada cuantía, mayor a derecha, con densidad de agua, sin signos de loculación. Leve derrame pericárdico. Corazón de tamaño conservado. Calcificación coronaria en la arteria DA. Grandes vasos mediastínicos de calibre conservado. Adenopatía de 11 mm paratraqueal inferior derecha. No se identifican lesiones óseas traumáticas ni infiltrativas. Tiroides levemente aumentada de tamaño. Signos de edema de las partes blandas de la pared torácica. Calcificación puntiforme en el seno renal derecho.

Impresión:
Derrame pleural bilateral moderado y leve derrame pericárdico. Algunos signos de edema intersticial pulmonar. Condensaciones multifocales, pueden reflejar edema alveolar o ser de origen inflamatorio. Adenopatía paratraqueal inferior derecha. Bocio difuso. Ateromatosis coronaria.